TC de tórax
Hallazgos: Contraste adecuado de la arteria pulmonar y sus ramas, no se observaron defectos de llenado compatibles con trombos. Tronco de la arteria pulmonar de calibre normal. Corazón de tamaño normal, no se observa derrame pericárdico. Derrame pleural izquierdo leve. Neumotórax izquierdo laminar. Atelectasias segmentarias basales en el lóbulo inferior izquierdo y del segmento superior del lóbulo inferior derecho. No se observaron focos de condensación ni adenopatías. Catéter de quimioterapia con extremo distal insinuado en aurícula derecha. Sin lesiones óseas de carácter agresivo.
Impresión diagnóstica: Sin evidencias de tromboembolismo pulmonar. Leve hidroneumotórax izquierdo. Atelectasias bilaterales.